TC de tórax
Descripción de hallazgos: Arbol tráqueo bronquial principal permeable. No se observan imágenes de condensación. Escaso enfisema paraseptal en lóbulos superiores. Nódulo pulmonar ubicado en segmento anterior del lóbulo superior derecho, de 5 mm. Pequeña opacidad focal alargada con algunas calcificaciones en segmento basal lateral del lóbulo inferior izquierdo. No se observa derrame pleural ni neumotórax. Grandes vasos mediastínicos de calibre normal. Placas de ateroma hipodensas parietales aórticas. Corazón de tamaño normal. No se observa derrame pericárdico. Linfonodos periesofágicos de 7 mm.
Impresión diagnóstica: Nódulo pulmonar derecho de naturaleza indeterminada. Enfisema pulmonar leve. Ateromatosis aórtica.